INFORME DE TC DE TÓRAX
DESCRIPCIÓN DE HALLAZGOS: Árbol tráqueo bronquial principal permeable. Corazón de tamaño normal. No se identifica derrame pericárdico. Aorta y tronco supra aórticos principales permeables, de calibre normal. No se identifican adenopatías mediastínicas. No se observa focos de condensación ni nódulos. No se observa derrame pleural ni neumotórax.
IMPRESIÓN: Examen sin hallazgos de significado patológico.